TC de tórax
Descripción de hallazgos: Vía aérea principal permeable. No se observa focos de condensación. Algunas opacidades en vidrio esmerilado en la periferia del segmento lateral del lóbulo medio, inespecíficas. Leve enfisema pulmonar de predominio paraseptal. No se identifica nódulos pulmonares sospechosos ni derrame pleural. Grandes vasos mediastínicos de calibre conservado. Algunas placas de ateroma calcificadas parietales en la raíz aórtica. No se observa placas ateromatosas calcificadas en la aorta ascendente ni en los troncos supraaórticos. Corazón de tamaño normal, sin derrame pericárdico. Calcificaciones en arterias coronarias. La distancia mínima entre el pericardio y la pared torácica es de 10 mm, medida a nivel del tercio inferior del cuerpo esternal. No se observa adenopatías mediastínicas. Algunos linfonodos calcificados hiliares derechos. Esqueleto torácico sin lesiones infiltrativas.
Impresión: Leve enfisema pulmonar. Ateromatosis aortocoronaria.